Hallazgos: En el territorio vascular pulmonar no se observan defectos de llene que sugieran tromboembolismo. EL tronco de la arteria pulmonar es de calibre normal, mide 1.8 y la relación ventrículo derecho-ventrículo izquierdo es menor de 1. Tráquea y bronquios principales permeables. Leve engrosamiento de paredes bronquiales inespecíficos en ambos pulmones. No se observan focos de condensación ni signos de enfermedad intersticial. No se observan nódulos pulmonares. Grandes vasos de configuración y calibre conservado. Corazón de tamaño normal. No se observan linfonodos hiliares o mediastínicos aumentados de tamaño. Cambios post quirúrgicos mamarios derechos.
Impresión: Examen negativo para tromboembolismo pulmonar.